TOMOGRAFÍA COMPUTADA DE TÓRAX
HALLAZGOS: Adecuado contraste de la arteria pulmonar y sus ramas, no se identifica imágenes sugerentes de trombos. Tronco de la arteria pulmonar de calibre normal. Corazón de tamaño normal, no se observa derrame pericárdico. Aorta de calibre normal, con algunas calcificaciones parietales. No se observa adenopatías. Pequeña hernia hiatal por deslizamiento. No se observa derrame pleural. Vía aérea principal permeable. Mínimo enfisema pulmonar centrolobulillar. Bandas atelectásicas bibasales. No se observa condensaciones ni nódulos sospechosos. Esqueleto torácico sin lesiones destructivas.
IMPRESIÓN DIAGNÓSTICA: Sin evidencias de tromboembolismo pulmonar. Ateromatosis aórtica.